Tomografía computada de tórax

Hallazgos:
Artefacto de movimiento respiratorio que limita la interpretación del examen. En estas condiciones: Tráquea y bronquios principales permeables, con secreciones en el extremo distal de la traquea y bronquio fuente derecho que ocluye parcialmente el lumen. Traqueocele posterolateral derecho. Disminución de volumen del pulmón derecho, con probable lobectomía superior y media derecha y gruesas bandas parcialmente calcificadas pleurales derechas, probablemente postquirúrgicas, sin lograr definirse derrame o colecciones pleurales en este estudio sin contraste. No se observan focos de condensación ni nódulos pulmonares sospechosos mayores de 6 mm. Atelectasias subsegmentarias de segmentos basales posteriores. No se identifica neumotórax. Corazón de tamaño normal. Calcificaciones en arterias coronarias. Grandes vasos mediastínicos de trayecto y calibre habituales. Con ateromatosis calcificada aórtica y de vasos supraaórticos.. No se observa linfonodos mediastínicos aumentados de tamaño. Esqueleto torácico sin lesiones destructivas evidentes. Nódulo superior renal derecho de 26 mm y -1 UH compatible con adenoma.

Impresión:
Cambios postquirúrgicos en el pulmón derecho según lo descrito. Ateromatosis aortocoronaria y de vasos supraaórticos.